TC de tórax
Descripción de hallazgos: Árbol traqueo-bronquial principal permeable. No se identifica imágenes de condensación. Nódulo de 5 mm poligonal del segmento superior del lóbulo inferior derecho. No se observa nódulos sospechosos. Superficies pleurales sin alteraciones. Mínima cantidad de liquido pericárdico. Corazón de tamaño normal. Calcificaciones coronarias y del anillo mitral. Stent en arteria DA. Grandes vasos mediastínicos de trayecto y calibre normales. La aorta torácica presenta placas de ateroma parcialmente calcificadas en todos sus segmentos, incluida la raíz y la aorta ascendente. No se observan linfonodos mediastínicos aumentados de tamaño. Esqueleto torácico sin lesiones.
Impresión diagnóstica: Ateromatosis cálcica aortocoronaria.